TC de tórax

Hallazgos:
Árbol tráqueo-bronquial principal permeable. Grandes vasos mediastínicos de trayecto y calibre normal. Pulmones hipoinsuflados, sin imágenes de condensación. Nódulo sólido de 4 mm en el segmento apical del lóbulo superior derecho, sin cambios. No se observa derrame pleural. En mediastino superior se identifica un linfonodo de 10 mm de diámetro mayor, que aumentó de tamaño respecto a examen previo (4 mm). Corazón de tamaño normal.

Impresión:
Nódulo del lóbulo superior derecho sin cambios con respecto a estudio previo. Aumento de tamaño de linfonodo mediastínico superior.